Informe de TC de tórax

Descripción de hallazgos:
Árbol traqueo-bronquial principal permeable, con escasas impactaciones mucosas en bronquios subsegmentarios de ambos lóbulos superiores. Finas bronquiectasias cilindricas en LM y lingula. Pulmones adecuadamente insuflados, sin imágenes de condensación, con algunos nódulos centrolobulillares bilaterales de densidad de en vidrio esmerilado, menores de 5mm. y mínimo enfisema centrolobulillar y paraseptal. Opacidades retractiles en vértice de ambos pulmones, mayor a derecha, de aspecto residual. Superficies pleurales y pericardio sin alteraciones. Corazón de tamaño normal. Grandes vasos mediastínicos de trayecto y calibre normales. El tronco de la arteria pulmonar mide 22mm. Escasas calcificaciones parietales aorticas. No se observan linfonodos mediastínicos aumentados de tamaño. Esqueleto torácico sin lesiones.

Impresión diagnóstica:
Nódulos bilaterales en vidrio esmerilado e impactaciones mucosas que sugieren enfermedad de vía aérea de etiología inflamatoria-infecciosa. Ateromatosis aortica.